INFORME DE TC DE TÓRAX
HALLAZGOS: Árbol traqueo-bronquial principal permeable. Tubo endotraqueal a 25 mm de la carina. A nivel de segmento basal lateral del lóbulo inferior derecho se observa masa pulmonar periférica que mide aproximadamente 40 x 52 x 30 mm, que contacta ampliamente la pleura visceral, sin contacto con pared costal. Se observan bronquios en su periferia. Atelectasia pasiva del LID y LII, con bronquios permeables. No se observan otros nódulos pulmonares sospechosos. Mínimo derrame pleural derecho, derrame pleural izquierdo laminar. Corazón de tamaño normal. Pericardio sin alteraciones. Grandes vasos mediastínicos de calibre y trayecto conservados. Algunas calificaciones parietales aórticas. Linfonodos hiliar derecho de 9 mm, linfonodo subcarinal de 10 mm. Reservorio de quimioterapia en pared torácica anterior derecha, con catéter distal en vena cava superior. Espondilosis dorsal. No se observa lesiones infiltrativas óseas. Sonda enteral con extremo distal en estómago.
IMPRESIÓN DIAGNÓSTICA: Masa pulmonar en Lóbulo inferior del pulmón derecho. Derrame pleural leve a derecha y laminar a izquierda. Linfonodos aumentados de tamaño en hilio pulmonar derecho y mediastino subcarinal.